Hallazgos:
Marcapaso en pared torácica superior izquierda con electrodos a nivel de la orejuela, y ventrículo derecho, este último con su extremo distal a nivel del apex, donde sobrepasa el plano miocárdico en aproximadamente 6 mm. No se observa hematoma, alteración de la densidad de la grasa ni derrame pericárdico regional. Aorta torácica de calibre normal. Arteria pulmonar de calibre conservado. Calcificaciones en arterias coronarias. Tráquea y bronquios principales permeables, no hay focos de condensación, atelectasia ni derrame pleural. Pequeñas densidades periféricas en el lóbulo inferior izquierdo, posiblemente residuales

Impresión:
Control de implante de marcapaso en que se verifica paso del electrodo de ventrículo derecho hacia tejido adiposo pericárdico, sin evidencias de hematoma, ni derrame pericardico asociado.